Hallazgos:
Vía aérea principal permeable. Persiste la masa pulmonar sólida del segmento apical del lóbulo superior derecho, retráctil, con nódulos satélite, mide aproximadamente 37 x 36 mm en el plano axial (35 x 30 mm en examen previo). Se ha resuelto el derrame pleural bilateral. Nódulo sólido de 5 mm en segmento lateral del lóbulo medio (imagen 170), que no ha variado. En este control no es visible el nódulo del segmento anterior del lóbulo superior izquierdo ni otros nódulos pequeños derechos. Grandes vasos mediastínicos permeables. Extensa enfermedad ateromatosa de la aorta y los troncos supraaórticos, con placas de superficie ulcerada, especialmente en el arco y aorta descendente. Linfonodos mediastínicos de hasta 10 mm. Hernia hiatal por deslizamiento. Corazón con leve aumento de tamaño de la aurícula izquierda. No se observa derrame pericárdico. Sin lesiones óseas de carácter agresivo. Calcificaciones en el lóbulo hepático izquierdo, en el bazo y en el riñón izquierdo. Nódulo hipodenso renal derecho de aspecto quístico.

Impresión:
Masa pulmonar del lóbulo superior derecho, de aspecto neoplásico, de mayor tamaño. Resolución del derrame pleural bilateral y de varios nódulos pulmonares. Nódulo sólido del lóbulo medio, sin cambios. Extensa enfermedad ateromatosa aórtica. Hernia hiatal.